HALLAZGOS:
Vía aérea central permeable. No se observa focos de condensación ni nódulos de carácter sospechoso. Opacidades reticulares subpleurales apicales derechas, sin cambios respecto de estudio previo. Cisura accesoria del lóbulo inferior derecho. Superficies pleurales y pericardio sin alteraciones. Corazón de tamaño normal. Grandes vasos mediastínicos de trayecto y calibre normales. No se observa linfonodos mediastínicos aumentados de tamaño. Esqueleto torácico sin lesiones destructivas evidentes.

IMPRESIÓN DIAGNÓSTICA:
Examen sin evidencias de diseminación secundaria de primario conocido.